Hallazgos: Vía aérea permeable. Corazón de configuración normal. No se observa derrame pericárdico. Adenopatías paratraqueales, prevasculares, ventana aortopulmonar y subcarinales de hasta 11 ml de diámetro menor. Áreas de opacidad en vidrio esmerilado de distribución difusa, bilateral y multifocal, con engrosamiento septal interlobulillar y patrón de empedrado en ambos pulmones. Se asocia a relleno alveolar perobronquiolar predominantemente en bases pulmonares. No se observa derrame pleural ni neumotórax. En el segmento visible del abdomen se observa signos de daño hepático crónico asociado a esteatosis hepática.
Impresión: Compromiso parenquimatoso pulmonar bilateral multifocal compatible con neumopatía COVID19. Adenopatías mediastínicas probablemente reactivas. Signos de daño hepático crónico asociado a esteatosis.